Informe de TC de tórax
Hallazgos: Tráquea y bronquios fuentes permeables. Grandes vasos mediastínicos de calibre y trayecto conservado. Pulmones sin focos de condensación o nódulos. Finas bandas atelectásicas en ambas bases pulmonares. Linfonodos mediastínicos normales No se observa derrame pleural ni neumotórax. Corazón de tamaño conservado. En ventana ósea destaca múltiples lesiones líticas y escleróticas a nivel de cuerpos vertebrales dorsales y costales.
Impresión: Sin evidencias de neoplasia pulmonar. Múltiples lesiones líticas y escleróticas en columna dorsal y costales compatibles con compromiso neoplásico secundario.